INFORME DE TC DE TÓRAX
DESCRIPCIÓN DE HALLAZGOS: Árbol traqueo-bronquial principal permeable. Escaso contenido mucoso en la tráquea. Densidades lineales de aspecto cicatricial en el segmento apical del LSD, asociado a bronquiectasias por tracción y nódulo calcificado. Pulmones sin imágenes de condensación ni nódulos mayores a 4 mm. Atelectasias subsegmentarias en lóbulos inferiores. Superficies pleurales sin alteraciones. Corazón de tamaño normal. Pericardio sin derrame. Extensas calcificaciones en arterias coronarias. Grandes vasos mediastínicos de trayecto y calibre normales. Placas de ateroma calcificadas marginales en arco aórtico distal, aorta descendente proximal y tronco arterial braquiocefálico. Pequeñas calcificaciones en el plano valvular aortico. No se observa linfonodos mediastínicos aumentados de tamaño. Esqueleto torácico sin lesiones traumáticas ni infiltrativas evidentes.
IMPRESIÓN: Ateromatosis aorto-coronaria. Lesiones de aspecto cicatricial en el LSD